TOMOGRAFÍA COMPUTADA DE TÓRAX
ANTECEDENTES: Neoplasia de colon. Control.
DESCRIPCIÓN DE HALLAZGOS: No se observa aparición de nódulos pulmonares o focos de condensación. Superficies pleurales normales. Corazón y grandes vasos mediastínicos sin variaciones. Linfonodos hiliares y mediastínicos de tamaño normal. Vía venosa con extremo en vena cava superior. Estructura ósea sin lesiones.
IMPRESIÓN DIAGNÓSTICA: Examen sin hallazgos sugerentes de diseminación en el tórax.